Informe de TC de tórax
Descripción de hallazgos: Examen técnicamente adecuado, con buena opacificación de la arteria pulmonar y sus ramas. Dilatación y defectos de llene hipodensos, centrales, que comprometen la rama para el segmento anterior del lóbulo superior derecho y en las ramas para los segmentos basal lateral y basal anteromedial del lóbulo inferior izquierdo. Tronco de la arteria pulmonar de 30 mm de diámetro, sin variaciones en comparación al estudio previo. Cámaras cardiacas de tamaño conservado, con relación VD/VI < 1. Ateromatosis parcialmente calcificada del arco aórtico y de arterias coronarias. Catéter epicutáneo izquierdo con extremo distal en vena innominada. No se observa adenopatías. Leve derrame pleural bilateral, de discreta mayor cuantía que en estudio previo. Pericardio sin alteraciones. Árbol traqueo-bronquial principal permeable. Leve enfisema paraseptal. Atelectasia parcial de los lóbulos inferiores y del segmento posterior del lóbulo superior derecho. Ha disminuido levemente de tamaño el foco condensación del segmento posterior del lóbulo superior derecho. Ha aparecido un foco de condensación con densidad heterogénea periférico de base pleural en el segmento anterior del lóbulo superior derecho. También ha aparecido una tenue área de vidrio esmerilado en el segmento basal anteromedial del lóbulo inferior izquierdo adyacente a la atelectasia. Resto del estudio sin nuevos hallazgos de relevancia que consignar.
Impresión: Tromboembolismo pulmonar de aspecto agudo segmentario bilateral, sin signos de sobrecarga derecha. Foco de condensación anterior en el lóbulo superior derecho y de vidrio esmerilado basal izqueirdo, que, por su morfología, pueden corresponder a infarto - hemorragia pulmonar. Leve derrame pleural bilateral, mayor que en examen previo. Disminución de tamaño del foco condensación del segmento posterior del lóbulo superior derecho. Resto del estudio sin nuevos hallazgos.